Tomografía computada de tórax
Hallazgos: Examen técnicamente adecuado, con buena opacificación de la arteria pulmonar y sus ramas. No se observan defectos de llene en el árbol arterial pulmonar compatibles con trombos. Tronco de la arteria pulmonar de 24 mm de diámetro. Cámaras cardiacas de tamaño conservado, con relación VD/VI < 1. Grandes vasos mediastínicos sin alteraciones. No se observan linfonodos mediastínicos aumentados de tamaño. Superficies pleurales y pericardio sin alteraciones. Árbol traqueo-bronquial principal permeable. Pulmones adecuadamente insuflados. Se han resuelto el foco de condensación del segmento apical del lóbulo superior derecho. Atelectasias subsegmentarias del lóbulo inferior derecho. Condensación - atelectasia del lóbulo inferior izquierdo. Disminución del derrame pleural bilateral, actualmente de leve cuantía a izquierda y laminar a derecha. Esqueleto torácico sin lesiones de aspecto agresivo.
Impresión: Examen sin evidencia de tromboembolismo pulmonar. Condensación - atelectasia del lóbulo inferior izquierdo. Leve derrame pleural izquierdo y laminar derecho.